TOMOGRAFÍA COMPUTADA DE TÓRAX

DESCRIPCIÓN DE HALLAZGOS:
Aorta torácica permeable y de calibre normal en todos sus segmentos. No se observa engrosamientos parietales, hematomas ni flap de disección. Orígenes de los troncos supraaórticos permeables, sin áreas de estenosis significativa. Raíz aórtica de calibre normal. Tronco arterial pulmonar de calibre normal, permeable, así como sus ramas principales. Corazón de tamaño normal. No se observa derrame pericárdico. El origen de las arterias coronarias es normal. No se identifica adenopatías mediastínicas, hiliares ni axilares. No se observa derrame pleural. Vía aérea principal permeable. No se observa focos de condensación ni nódulos pulmonares sospechosos. Esqueleto torácico sin lesiones traumáticas ni infiltrativas.

IMPRESIÓN:
Sin hallazgos patológicos.